HALLAZGOS:
Árbol traqueo-bronquial principal permeable. Pulmones adecuadamente insuflados, sin imágenes de condensación ni nódulos. No se observa derrame pleural. Corazón de tamaño normal. Pericardio sin alteraciones. Grandes vasos mediastínicos de trayecto y calibre normales. Tenue ateromatosis aórtica. Ha disminuido de tamaño la adenopatía paracardíaca derecha que en este control alcanza 7 mm. No se observan otros linfonodos mediastínicos aumentados de tamaño. Disminución de tamaño de las adenopatías axilares. Nódulos mamarios bilaterales, a derecha de 10 mm y izquierda de 7 mm, sin cambios, en unión de cuadrantes internos. Reservorio de quimioterapia en la pared torácica de la región pectoral derecha con extremo distal en vena cava superior. Pequeña hernia hiatal por deslizamiento. Esqueleto torácico sin evidencia de lesiones traumáticas ni destructivas.

IMPRESIÓN:
Disminución de tamaño de las adenopatías paracardíaca derecha y axilares. Nódulos mamarios bilaterales, sin cambios. Tenue ateromatosis aórtica. Pequeña hernia hiatal.